TC DE TÓRAX

HALLAZGOS:
Árbol tráqueo-bronquial principal permeable. Grandes vasos mediastínicos de trayecto y calibre normales. Calcificaciones parietales de la aorta y arterias coronarias. Pulmones bien insuflados, sin imágenes de condensación. Nódulo parcialmente calcificado de 18 mm.a nivel del lóbulo superior derecho, con un pequeño nódulo periférico de 3mm, benignos. Nódulo sólido de 4 mm en el segmento anterior del lóbulo superior derecho. Pequeño foco de condensación periférico lingular inferior. Derrame pleural laminar bilateral. Linfonodos mediastínicos paratraqueal derecho y pretraqueal aumentados de tamaño hasta 11 mm. Corazón aumentado de tamaño. Calcificaciones del anillo valvular mitral y de velos valvulares aórticos. Moderado derrame pericárdico.

IMPRESIÓN:
Nódulo sólido pulmonar derecho de naturaleza indeterminada. Pequeño foco de condensación lingular. Adenopatías mediastínicas, inespecíficas. Cardiomegalia. Moderado derrame pericárdico. Derrame pleural laminar bilateral. Ateromatosis aórtica y coronaria.